TC de tórax
Hallazgos: Vía aérea principal permeable. Nódulo subpleural en el segmento basal lateral del LII, sin cambios (imagen 216) Pulmones sin imágenes de condensación. Corazón de tamaño normal. Pericardio sin alteraciones. Grandes vasos mediastínicos de calibre y trayecto normales. No se observa linfonodos aumentados de tamaño. Esqueleto torácico sin lesiones traumáticas ni infiltrativas.
Impresión: Pequeño nódulo pulmonar izquierdo estable.